TC de tórax

Descripción de hallazgos:
Árbol traqueo-bronquial principal permeable. Sin imágenes de condensación No observo nodulos mayores de 4 mm. Opacidad lineal LSI, de aspecto residual. Superficies pleurales y pericardio sin alteraciones. No hay derrame pleural Corazón de tamaño normal. Grandes vasos mediastínicos de trayecto y calibre normales. El tronco de la arteria pulmonar mide 25 mm No se observan linfonodos mediastínicos aumentados de tamaño. Esqueleto torácico sin lesiones. Imagen hipodensa en el lóbulo tiroideo izquierdo de 8 mm de diámetro

Impresión diagnóstica:
Nodulo lóbulo tiroideo izquierdo.